Tomografía computada de tórax

Antecedentes clínicos:
Neoplasia recto. Nódulos pulmonares. Se compara con tomografía de marzo de 2019.

Hallazgos:
Los nódulos y opacidades nodulares bilaterales han aumentado significativamente de tamaño, miden hasta 22 mm en este control, el mayor de ellas en la base derecha adyacente a la superficie diafragmática. Persiste leve engrosamiento de paredes bronquiales, algo más destacado en el hemitórax derecho. Superficies pleurales normales. Aorta torácica y arteria pulmonar de calibre conservado. Aterosclerosis aórtica y coronaria. Corazón de tamaño normal. Linfonodos hiliares y mediastínicos sin alteraciones. Estructura ósea sin lesiones destructivas o infiltrativas. Leve disminución de altura cuerpo vertebral de L1.

Impresión diagnóstica:
Aumento significativo de tamaño de los nódulos y opacidades nodulares bilaterales al comparar con estudio anterior.